INFORME DE TC DE TÓRAX

DESCRIPCIÓN DE HALLAZGOS:
Se logra un adecuado contraste a nivel de arteria pulmonar y sus ramas segmentarias. No se identifican defectos de llene endoluminales compatibles con trombos. Arteria pulmonar de calibre normal. La relación ventrículo derecho - ventrículo izquierdo es menor a 1 y no se observan desviación del tabiques interventricular a la izquierda. Arteria aorta y tronco supra-aórticos de calibre normal y permeables. Tráquea y bronquios principales permeables y de calibre conservado. Tubo endotraqueal con extremo distal a 6 cm de la carina. Pulmones hipoinsuflados. Se observa una condensación basal izquierda y periférica en el segmento apicoposteior del lóbulo superior izquierdo, asociado a áreas en vidrio esmerilado y opacidades nodulares centrolobulillares en ambos ápices. Bandas atelectásicas subsegmentarias basales bilaterales. Neumotórax moderado a derecha estimado en 20% con tubo pleural en la cisura mayor. Derrame pleural laminar izquierdo. Linfonodos mediastínicos levemente aumentados de tamaño. Corazón de tamaño normal. Sonda enteral avanzada a estómago. Catéter venoso central derecho con extremo distal en vena cava superior. Enfisema del tejido celular subcutáneo lateral derecho.

IMPRESIÓN:
Examen negativo para tromboembolismo pulmonar. Condensación en el lóbulo superior izquierdo y basal izquierdo asociado a signos de bronquiolitis infecciosa. Derrame pleural izquierdo laminar. Moderado neumotórax derecho.